TC de tórax
Hallazgos: Cambios postquirúrgicos de lobectomía media. Elementos de sutura. Árbol traqueo-bronquial principal permeable. No se observa focos de condensación ni nódulos de carácter sospechoso. Pequeños nódulos pulmonares de hasta 5 mm en los segmentos basales del lóbulo inferior izquierdo (imágenes 189, 213, 217, y 234), presentes en el estudio previo y sin variaciones significativas. Nódulo en la cisura mayor izquierda de 4 mm (imagen 133), sin cambios con respecto al estudio previo. Opacidad en vidrio esmerilado periférica en el segmento basal lateral del lóbulo inferior derecho (imagen 168), similar al estudio previo. Bandas atelectásicas subsegmentarias en el lóbulo medio y lóbulo inferior derecho. Superficies pleurales pericardio sin alteraciones. Corazón de tamaño normal. Grandes vasos mediastínicos de calibre y trayecto normales. No se observa linfonodos mediastínicos aumentada de tamaño. Esqueleto torácico sin lesiones traumáticas ni infiltrativas evidentes.
Impresión diagnóstica: Cambios postquirúrgicos de lobectomía media. Pequeños nódulos pulmonares izquierdos estables.